TC de tórax
Descripción de hallazgos: Árbol traqueo-bronquial principal permeable. Marcado ascenso del hemidiafragma derecho, con atelectasia casi total de los lóbulos medio e inferior derecho. No se identifican imágenes de condensación. Pequeños nódulos pulmonares sólidos de entre 3 y 4 mm en língula inferior (imagen 109) y en segmentos basal posterior (imágenes 167, 194) y basal anteromedial (imagen 198) del lóbulo inferior izquierdo. Pequeños granulomas calcificados basales izquierdos y opacidades lineales atelectásicas. No se observa derrame pleural ni pericárdico. No se identifican linfonodos mediastínicos mayores de 10 mm. No se observa neumomediastino, colecciones ni imágenes sugerentes de masas en mediastino anterior. Grandes vasos mediastínicos de calibre y trayecto conservados. Corazón de tamaño normal, desviado a izquierda por ascenso del hemidiafragma. Esqueleto torácico sin lesiones de aspecto destructivo evidentes. Dispositivo subcutáneo y sonda en espesor del tejido celular subcutáneo, con catéter a cursando través de la región dorsal derecha. Reservorio en región pectoral derecha, con extremo distal del catéter en aurícula derecha.
Impresión: Marcada ascenso del hemidiafragma derecho, con atelectasia de los lóbulos medio e inferior ipsilateral. Pequeño nódulos pulmonares izquierdos, indeterminados.